Antecedentes clínicos: Obs enfermedad pulmonar intersticial.
Descripción de hallazgos: Tráquea y bronquios permeables. No se observan focos de condensación o signos de enfermedad intersticial. Opacidad nodular alargada de contornos lobulados e irregulares en el segmento apicoposterior izquierdo de 10 mm, con discreta retracción. No se observa derrame pleural. Aorta torácica y arteria pulmonar de calibre conservado. Placas de calcio la pared aórtica y arterias coronarias. Corazón de tamaño normal. No se observan adenopatías mediastínicas o hiliares. Estructura ósea sin lesiones destructivas o infiltrativas.
Impresión diagnóstica: Examen sin hallazgos sugerentes de enfermedad intersticial. Opacidad nodular irregular en el lóbulo superior izquierdo que podría corresponder a una lesión secuelar o cicatricial. Por seguridad se sugiere controlar en 3 meses. Aterosclerosis aórtica y coronaria.